INFORME DE TC DE TÓRAX
HALLAZGOS: Vía aérea principal permeable. Pulmones bien insuflados. No se observan imágenes de condensación ni nódulos. No se observa derrame pleural ni neumotórax. Grandes vasos mediastínicos de trayecto y calibre normales y permeables. Cámaras cardiacas de tamaño normal. No se observan linfonodos mediastínicos aumentados de tamaño.
IMPRESIÓN: Examen sin hallazgos patológicos.